Tomografía computada de tórax

Hallazgos:
Tráquea y bronquios de calibre normal, permeables. Disminución del tamaño de la mayoría de los nódulos pulmonares sólidos no calcificados bilaterales. Por ejemplo, el nódulo del segmento basal posterior izquierdo ahora mide 4 mm (imagen 198) y medía 6 mm. Nódulos pulmonares parcialmente calcificados en ambos lóbulos inferiores, sin variación. No han aparecido nuevos nódulos pulmonares. Resolución casi completa del vidrio esmerilado perihiliar. No se observan focos de condensación. Banda cicatricial en lóbulo superior derecho. Enfisema pulmonar centroacinar y leve cantidad de enfisema paraseptal, sin variaciones significativas. No se ha agregado derrame pleural. Corazón de tamaño normal. Arteria pulmonar de calibre conservado. Aorta calibre y trayecto normales. No se han agregado adenopatías en mediastino. Esqueleto torácico sin lesiones traumáticas o infiltrativas evidentes.

Impresión:
Nódulos pulmonares sólidos no calcificados bilaterales de menor tamaño que en examen previo. Resto del estudio sin cambios significativos.